Informe de TC de tórax

Antecedentes clínicos:
Descartar tromboembolismo pulmonar.

Hallazgos:
Artefacto por movimiento respiratorio, que disminuye la calidad de imagen. Adecuado contraste de la arteria pulmonar y sus ramas, no se identifica defectos de llene sugerentes de trombos. Tronco arterial pulmonar de calibre normal. Corazón de tamaño conservado, no se observa derrame pericárdico. Leve dilatación hasta 40 mm de la aorta ascendente. Extravasación de medio de contraste en fase angiográfica desde el origen de la AC común derecha, justo a nivel de la bifurcación del tronco braquiocefálico, de aproximadamente 2,4 mm, que se acompaña de importante aumento de volumen y densidad de las partes blandas cervicales inferiores derechas y mediastínicas derechas, hasta el nivel del bronquio fuente derecho, lo que determina desplazamiento de las estructuras de la línea media hacia la izquierda y compresión de las venas yugular interna derecha e innominada. Esta colección cérvico-mediastínica se llena intensamente con el medio contraste en fase venosa. Catéter yugular derecho con extremo distal en vena cava superior. Leve derrame pleural derecho, con densidad de agua. Atelectasia parcial del lóbulo inferior derecho y atelectasias subsegmentarias basales izquierdas. No se observa adenopatías. Vía aérea principal permeable. Tubo traqueal con extremo distal a 34 mm de la carina. Bronquiectasias varicosas en la língula. Esqueleto torácico sin lesiones destructivas.

Impresión:
Sin evidencias de tromboembolismo pulmonar. Lesión de arteria carótida común derecha proximal, con signos de sangrado activo, determinando extenso hematoma cervical inferior y mediastínico derecho. Leve dilatación de aorta ascendente. Leve derrame pleural derecho. Atelectasias bibasales. Bronquiectasias en la língula.